Antecedentes clínicos:
Obs síndrome paraneoplásico.

Hallazgos:
Artefactos de movimiento. Tráquea y bronquios permeables. Opacidades en vidrio esmerilado bibasales, de aspecto hipoventilatorio. No se observan focos de condensación o nódulos sospechosos. Superficies pleurales sin engrosamientos o derrame. Aorta torácica y arteria pulmonar de calibre conservado. Placas de ateroma en la pared aórtica y en arterias coronarias. Corazón de tamaño normal. No se observan adenopatías hiliares o mediastínicas. Linfonodos cervicales inferiores y axilares normales. Estructura ósea sin lesiones destructivas o infiltrativas.

Impresión diagnóstica:
Examen sin hallazgos sugerentes de enfermedad neoplásica en el tórax.